Informe de TC de tórax

Hallazgos:
Árbol traqueo-bronquial principal permeable. Pulmones hipoinsuflados, sin imágenes de condensación. Nódulo de 4 mm en el segmento apical del LSD. Nódulo de 2 mm en el segmento anterior del LSD. Nódulo de 5 mm, cisural, en el lóbulo medio. Bandas atelectásicas subsegmentarias en lóbulo inferior izquierdo adyacente a la aorta. Leve derrame pleural izquierdo. Pericardio sin alteraciones. Corazón de tamaño normal. Prótesis valvular aórtica. Ateromatosis aórtica. Troncos supraaórticos de trayecto y calibre normales. Dilatación de la aorta ascendente de hasta 42 mm. La aorta descendente mide hasta 50 mm a nivel supradiafragmático y presenta disección con origen a 13 mm distal a la emergencia de la arteria subclavia izquierda. En adquisición tardía se observa medio de contraste en el lumen falso de caudal a craneal desde el abdomen. No se observan linfonodos mediastínicos aumentados de tamaño. Esqueleto torácico sin lesiones traumáticas ni infiltrativas evidentes. Alambres de esternotomía contínuos.

Impresión:
Disección aórtica tipo B de Stanford. Leve dilatación de la aorta ascendente. Ateromatosis aórtica. Leve derrame pleural izquierdo. Pequeños nódulos pulmonares de naturaleza indeterminada.